Descripción de hallazgos:
Árbol tráqueo-bronquial principal permeable. Pulmones adecuadamente insuflados, sin imágenes de condensación. Nódulo en vidrio esmerilado de 5 mm en el segmento inferior de la língula, sin cambios significativos de tamaño ni densidad. No han aparecido nuevos nódulos pulmonares de aspecto sospechoso. Superficies pleurales y pericardio sin alteraciones. Grandes vasos mediastínicos de calibre normal. Vasos carotídeos comunes algo elongados. Corazón de tamaño normal. No se observa linfonodos mediastínicos aumentados de tamaño. Linfonodo axilar derecho levemente prominente, mide aproximadamente 20 x 10 mm, conservando su centro graso habitual y sin cambios. No se observan lesiones óseas traumáticas ni destructivas evidentes. Cambios degenerativos en columna dorsal. Pequeña hernia hiatal por deslizamiento.

Impresión:
Nódulo pulmonar lingular, estable. Resto del estudio sin cambios.